Informe de TC de tórax
Hallazgos: Los nódulos pulmonares visualizados en tomografía de Septiembre del 2009 no presentan cambios en su morfología ni tamaño. No han aparecido otros nódulos. No se observan focos de condensación ni signos de enfermedad intersticial. Grandes vasos de configuración y calibre normal. Ateromatosis aórtica y de arterias coronarias. Corazón de tamaño normal. No se observa linfonodos hiliares o mediastínicos aumentados de tamaño. Lesión focal hepática sin cambios al comparar con estudio previo. Quiste hepático. No se observan lesiones óseas.
Impresión: Nódulos pulmonares sin cambios al comparar con estudio previo. Ateromatosis aórtica y de arterias coronarias. Lesión focal hepática sin cambios al comparar con estudio anterior.